Tomografía computada de tórax

Antecedentes:
Neoplasia renal. Disnea. No se dispone de estudios previos para comparar.

Hallazgos:
En el territorio vascular pulmonar en no se observan defectos de llene que sugieran trombos. El tronco de la arteria pulmonar de calibre conservado, mide 27 mm. Corazón de tamaño normal, sin signos sobrecarga derecha. Aorta torácica trayecto y calibre conservado. Adenopatías mediastínicas e hiliares bilaterales de hasta 20 mm. Tráquea y bronquios centrales permeables. Ocupación de bronquios para segmentos basales de los lóbulos inferiores. Extensa condensación en ambos lóbulos inferiores, mayor a derecha con broncograma mucoso asociado, aspecto heterogéneo con uso de contraste y sin evidentes imágenes nodulares. Numerosas opacidades ramificadas en el lóbulo medio y menos evidentes en los dos segmentos superiores de los lóbulos inferiores y lóbulo superior izquierdo. Extenso foco de aumento atenuación en vidrio esmerilado y engrosamiento septal en el lóbulo superior derecho. Derrame pleural bilateral mayor a izquierda, en este último lado con imágenes nodulares pleurales. Lesiones óseas líticas en cuerpos vertebrales inferiores y elementos posteriores de D4. Adenopatías abdominales y nódulo suprarrenal derecho de aspecto secundario.

Impresión diagnóstica:
Examen sin hallazgos de tromboembolismo pulmonar. Metástasis pulmonares. Extensa condensación en los lóbulos inferiores. Foco de vidrio esmerilado en el lóbulo superior derecho, posiblemente inflamatorio. Derrame pleural bilateral mayor izquierda, en este último lado de aspecto neoplásico. Metástasis óseas. Adenopatías hiliares y mediastínicas. Adenopatías abdominales. Nódulo suprarrenal derecho.